Hallazgos: Árbol traqueo-bronquial principal permeable. Pulmones sin imágenes de condensación ni nódulos de aspecto sospechosos. No se observa derrame pleural ni neumotórax. Corazón de tamaño normal. Pericardio sin alteraciones. Grandes vasos mediastínicos de trayecto y calibre normales. No se observan linfonodos mediastínicos aumentados de tamaño. Cambios degenerativos de la columna dorsal. Catéter con reservorio en región pectoral izquierda con extremo distal en aurícula derecha.
Impresión: Examen sin evidencias de diseminación torácica de primario conocido.